TC de tórax

Antecedentes clínicos: Obs. TEP. Hallazgos Examen técnicamente adecuado, con buena opacificación de la arteria pulmonar y sus ramas. No se observan defectos de llene en el árbol arterial pulmonar compatibles con trombos. Tronco de la arteria pulmonar de 25 mm de diámetro. Corazón aumentado de tamaño, con relación VD/VI < 1. No se visualizan derrame pericárdico Grandes vasos mediastínicos sin alteraciones. Ateromatosis cálcica aorto coronaria No se observan linfonodos mediastínicos aumentados de tamaño. Árbol traqueo-bronquial principal permeable. Pulmones adecuadamente insuflados, sin imágenes de condensación. Leve engrosamiento septal liso e imágenes de vidrio esmerilado bilaterales, impresiona secundario a congestión. Nódulo calcificado pleural en relación al segmento anterior del lóbulo inferior izquierdo, de aspecto benigno. Esqueleto torácico sin lesiones traumáticas ni infiltrativas evidentes. Espondilosis dorsal

Impresión:
Examen sin evidencias de tromboembolismo pulmonar. Cardiomegalia. Ateromatosis cálcica aortocoronaria. Algunos signos de congestión pulmonar.